TOMOGRAFÍA COMPUTADA DE TÓRAX
DESCRIPCIÓN DE HALLAZGOS: Válvula aórtica bicúspide bicomisural, sin rafe, con importante esclerosis valvular cálcica y calcio score medido en 4868 UA. Leve hipertrofia ventricular concéntrica izquierda, con septo basal medido en 12 mm y pared lateral en 10 mm. Corazón de tamaño normal. Aurícula izquierda dilatada. Origen habitual de arterias coronarias, próximo a unión y sino tubular. Las medidas de la raíz y aorta ascendente por las siguientes. Anillo valvular aórtico con gruesa calcificación incluida en la medición: 31 x 25mm. Senos de Valsalva: 39 x 38 x 43 mm. Unión sino tubular: 33 x 36 mm. Aorta torácica tubular ascendente: 37 x 37 mm. Aorta ascendente distal: 34 x 34 mm. Cayado aórtico: 26 x 28 mm. Aorta descendente proximal: 24 x 26 mm. Aorta descendente distal supradiafragmática: 22 x 22 mm. No se identifican flap de disección ni hematoma murales. Tronco vasculares supraaórticos de origen habitual, permeables. 3Al comparar con estudio anterior se observa leve mayor dilatación de la raíz aórtica, medía hasta 41 mm en estudio previo. VD a 12 mm del reborde esternal posterior. No se identifican calcificaciones en aorta tubular ascendente distal anterior. No se observa derrame pericárdico. Arteria pulmonar de 25 mm. Traqueo-bronquial de calibre normal, permeable. No se identifican áreas de condensación ni lesión nodular pulmonares. No se han agregado derrame pleural. No se observan adenopatías mediastínicas. No se han agregado lesiones óseas.
IMPRESIÓN DIAGNÓSTICA: Válvula aórtica bicúspide con importante esclerosis cálcica. Leve mayor dilatación de la raíz aórtica. Leve hipertrofia concéntrica ventricular izquierda. Resto sin variación.